TC de tórax

Hallazgos:
Examen limitado por artefacto de movimiento respiratorio. Tráquea y bronquios principales permeables. Leves cambios cicatriciales apicales. Atelectasias en ambos lóbulos inferiores. No se observan nódulos pulmonares sospechosos. Escasas imágenes quísitcas enfisematosas en el LSD. Aorta elongada y tortuosa, con calcificaciones parietales. Ateromatosis cálcica a nivel del cayado aórtico, de la aorta descendente y abdominal, además de ateromatosis del tronco arterial braquiocefálico. La aorta ascendente mide 36 mm y la aorta descendente mide 27 mm de diámetro respectivamente. El tronco de la arteria pulmonar mide 28 mm. de diámetro. Linfonodo mediastínicos e hiliares de tamaño normal. Corazón de tamaño normal. Pericardio sin alteraciones. Ateromatosis de las arterias coronarias. Superficie pleural sin alteraciones. No se observa derrame pleural ni neumotórax. Hígado aumentado de tamaño a expensas del lóbulo hepático izquierdo, de contornos nodulares, de densidad conservada. Múltiples lesiones osteolíticas en la columna cervical, dorsal y lumbar, en los arcos costales en forma bilateral y en el esternón. Aplastamientos vertebrales múltiples.

Impresión diagnóstica:
Leves cambios cicatriciales apicales y atelectasias bibasales. Ateromatosis aórtica y coronaria. Signos de daño hepático crónico. Lesiones óseas líticas en la columna, en las costillas y en el esternón, según lo descrito.